Informe de TC de tórax

Descripción de hallazgos:
Árbol traqueobronquial principal permeable. No se observan focos de condensación. Nódulo pulmonar de 5 mm en el segmento posterior del LSD (imagen 117), sin variación. Finas bandas atelectásicas en la base pulmonar izquierda. Sin derrame pleural. Grandes vasos mediastínicos de trayecto y calibre habitual. Corazón de tamaño normal, sin derrame pericárdico. No se observan adenopatías en el mediastino. Fractura del tercio lateral de la clavícula derecha, sin formación de puentes óseos, de bordes escleróticos, con mínimo desplazamiento anterior, sin cambios. Trayecto radiolúcido en el proceso transverso derecho de T1, sin formación de puentes óseos, de bordes escleróticos, sin desplazamiento. Fracturas del arco anterior de la tercera y cuarta costilla derecha, y del arco posterior de la cuarta, quinta y sexta costillas derechas con consolidación en evolución, mayor respecto a estudio previo. Fracturas de arco anterior y lateral de la 4ª a la 10ª costilla izquierda, con incipiente formación de callos óseos.

Impresión:
Fracturas costales bilaterales con signos de consolidación en evolución. Fractura clavicular derecha, sin cambios. Fractura del proceso transverso derecho de T1, no consolidada.